TC de tórax

Hallazgos:
Árbol tráqueo-bronquial principal permeable. Grandes vasos mediastínicos de trayecto y calibre normal. Pulmones bien insuflados, sin imágenes de condensación. Nódulos sólidos de 2 y 3 mm en el lóbulo inferior derecho, otro nódulo de 3 mm en el segmento basal lateral del lóbulo inferior izquierdo. Nódulos de 3 mm en el segmento basal posterior del LII. Nódulo de 5 mm en el segmento lingular inferior. Imagen quística de 23 mm en el segmento superior del lóbulo inferior derecho. No se observa derrame pleural. No se observa linfonodos mediastínicos aumentados de tamaño. Corazón de tamaño normal. Esplenogemalia. Quistes renales izquierdos. Formación nodular densa cortical izquierda que puede corresponder a un quiste con contenido espeso o un nódulo sólido.

Impresión:
Pequeños nódulos pulmonares de naturaleza indeterminada que pueden corresponder a implantes secundarios. Esplenomegalia. Quistes renales. Lesión focal nodular izquierda ¿quiste con contenido proteinaceo? Se sugiere considerar evaluación con ecotomografía.